INFORME DE TC DE TÓRAX

DESCRIPCIÓN DE HALLAZGOS:
Aorta ascendente de calibre normal, presenta una pequeña calcificación parietal a nivel de raíz aórtica de 6 mm. Presenta una distancia de por lo menos 20 mm respecto al aspecto posterior del esternón. El arco aórtico se observa de calibre normal, con pequeña calcificación parietal de 3 mm en su tercio posterior. Aorta descendente de calibre normal, con algunas calcificaciones parietales. Resto de grandes vasos mediastínicos de calibre y trayecto normales. No se observa derrame pleural. Pericardio sin alteraciones. Corazón de tamaño normal. Ateromatosis cálcica de arterias coronarias. Árbol tráqueo bronquial principal permeable. No se identifican imágenes de condensación. Imagen nodular en vidrio esmerilado a nivel del segmento superior del lóbulo inferior derecho, de 6 mm. ( Img.49). No se observan otras imágenes nodulares de aspecto sospechoso. No se observa linfonodos mediastínicos aumentados de tamaño. Vesícula biliar normalmente distendida, con imagen calcificada en su interior. Esqueleto torácico sin lesiones óseas destructivas ni de aspecto agresivo. IMPRESIN TOMOGRAFICA: Ateromatosis aorto coronaria. Nódulo pulmonar subsólido, de naturaleza indeterminada, se sugiere controlar. Colelitiasis.